TOMOGRAFÍA COMPUTADA DE TÓRAX

HALLAZGOS:
Vía aérea principal permeable. No se observa focos de condensación. Pequeños focos de engrosamiento pleuroparenquimatoso apicales bilaterales, inespecíficos. No se identifica nódulos pulmonares de carácter sospechoso ni derrame pleural. Grandes vasos mediastínicos permeables y de calibre conservado. Algunas placas de ateroma predominantemente hipodensas aórticas. Corazón de tamaño conservado. No se observa derrame pericárdico. No se observa adenopatías. Esqueleto torácico sin lesiones infiltrativas. Muy pequeñas imágenes hipodensas tiroideas. Calcificación puntiforme en la mama izquierda.

IMPRESIÓN:
Sin evidencia de diseminación secundaria.